Informe de TC de tórax

Hallazgos:
Examen técnicamente adecuado, con buena opacificación de la arteria pulmonar y sus ramas. No se observan defectos de llene en el árbol arterial pulmonar compatibles con trombos. Tronco de la arteria pulmonar de 27 mm de diámetro. Cámaras cardiacas de tamaño conservado, con relación VD/VI < 1. No se observa derrame pericárdico. Grandes vasos mediastínicos de calibre y trayecto conservados. No se observan linfonodos mediastínicos mayores a 10 mm. Tráquea y bronquios principales permeables. Derrame pleural bilateral, de moderada-severa cuantía a derecha y leve a izquierda. No se observa imágenes de condensación. Tenues opacidades nodulares mal definidas en vidrio esmerilado en lóbulo superior izquierdo que pueden estar en contexto inflamatorio. Nódulos tiroideos bilaterales. Reservorio de quimioterapia en región pectoral derecha con extremo distal en unión cavo atrial. Catéter venoso yugular interna izquierda, con extremo en vena cava superior. No se observan lesiones óseas infiltrativas ni destructivas.

Impresión:
Examen sin evidencias de tromboembolismo pulmonar. Derrame pleural bilateral, de moderada-severa cuantía a derecha y leve a izquierda. Opacidades en vidrio esmerilado a izquierda que pueden estar en contexto inflamatorio. Nódulos tiroideos bilaterales.